Tomografía computada de tórax

Hallazgos:
Leve artefacto de movimiento. Adecuado contraste de arteria pulmonar y ramas principales. No se observa defectos de llene sugerentes de trombos. El tronco de la arteria pulmonar mide aproximadamente 24 mm. Cámaras cardiacas de tamaño normal, con una relación ventrículo derecho - ventrículo izquierdo menor a 1. Aorta permeable y de calibre normal. No se observan linfonodos mediastínicos mayores de 10 mm. Vía aérea principal permeable. No se observan imágenes de condensación. Fenómenos atelectásicos bibasales. Exostosis de la cara medial del sexto arco costal derecho, que pudiera estar dado por fractura antigua.

Impresión diagnóstica:
Examen sin evidencias de tromboembolismo pulmonar.